Tomografía computada de tórax

Hallazgos:
Se obtuvo buena representación del tronco y las ramas de la arteria pulmonar. No se observan defectos de llenado sugerentes de trombos. Calibre del tronco de la arteria pulmonar es normal, alcanzando 2,6 cm. La relación entre el diámetro del ventrículo derecho y el ventrículo izquierdo es cercana a 1. Corazón aumentado de tamaño. Leve cantidad de derrame pericárdico. No se observa derrame pleural ni linfonodos mediastínicos mayores de 10 mm. A nivel del parénquima pulmonar no observo focos de condensación. Bandas atelectásicas bibasales. El calibre de las arterias bronquiales se encuentra dentro de lo normal.

Impresión diagnóstica:
Examen negativo para TEP. Cardiomegalia. Leve derrame pericárdico.